TC DE TÓRAX

HALLAZGOS:
Examen técnicamente adecuado, con buena opacificación de la arteria pulmonar y sus ramas. No se observan defectos de llene en el árbol arterial pulmonar compatibles con trombos. Tronco de la arteria pulmonar de 25 mm de diámetro. Cámaras cardiacas de tamaño conservado, con relación VD/VI < 1. Grandes vasos mediastínicos sin alteraciones. Ateromatosis calcificada aórtica y algunas de sus ramas. Se observan varios linfonodos mediastínicos aumentados de tamaño, principalmente subcarinales. Pericardio sin alteraciones. Leve derrame pleural bilateral. Árbol traqueo-bronquial principal permeable. Leve engrosamiento peribronquial mayor en las bases. Pulmones adecuadamente insuflados. Áreas parcheadas en vidrio esmerilado y condensaciones bilaterales en bases pulmonares. Leve enfisema pulmonar apical derecho. Esqueleto torácico sin lesiones.

IMPRESIÓN DIAGNÓSTICA:
Examen sin evidencias de tromboembolismo pulmonar. Derrame pleural bilateral asociado a condensaciones bilaterales y engrosamiento peribronquial. Leve enfisema derecho.